TOMOGRAFÍA COMPUTADA DE TÓRAX

DESCRIPCIÓN DE HALLAZGOS:
Se logra adecuado contraste a nivel de arteria pulmonar y sus ramas segmentarias. Se observa defectos de llene endoluminal compatible con trombosis a nivel de la arteria pulmonar derecha y rama interlobar y superior de la arteria pulmonar izquierda, con extensión a ramas para múltiples segmentos. Arteria pulmonar de calibre normal alto, mide hasta 29mm de diámetro máximo. La relación ventrículo derecho - ventrículo izquierdo es levemente mayor a 1, sin desviación del tabique interventricular hacia la izquierda. Aorta toráxica, troncos arteriales supra aorticos y arteria pulmonar de calibre normales y permeables. Corazón de tamaño normal, sin derrame pericardico. Árbol tráqueo-bronquial principal de calibre normal y permeable. Pulmones bien insuflados, sin condensación ni nódulos. No hay derrame pleural ni neumotórax. No se observa linfonodos mediastínicos mayores a 10 mm.

IMPRESIÓN:
Hallazgos compatibles con tromboembolismo pulmonar agudo, bilateral, asociado a signos de sobrecarga ventricular derecha.